Hallazgos: Árbol traqueobronquial principal permeable. No se observan imágenes de condensación ni nódulos sospechosos. Atelectasia que compromete casi completamente los segmentos basales posterior y lateral del lóbulo inferior izquierdo, con obstrucción del bronquio común para estos segmentos. Opacidades en vidrio esmerilado adyacentes a las bandas atelectásicas. Bandas atelctásicas subsegmentarias de segmentos basales posteriores del lóbulo inferior derecho. No se observa derrame pleural ni pericárdico. Corazón de tamaño normal. Grandes vasos mediastínicos de trayecto y calibre normal. Ateromatosis cálcica de vasos supraaórticos, aorta y arterias coronarias. No se observan linfonodos mediastínicos aumentados de tamaño. Fractura de rasgo transverso del tercio medio del cuerpo esternal, con desplazamiento de 4 mm del segmento distal hacia anterior, de aspecto reciente.
Impresión: Atelectasias que comprometen casi completamente los segmentos posterior y lateral del lóbulo inferior izquierdo, asociada a obstrucción del bronquio común, de causa indeterminada. Considerar tapón mucoso dentro del diagnóstico diferencial, imprescindible controlar. Atelectasias subsegmentarias de la basa pulmonar derecha. No se observan focos de relleno alveolar típicos de neumonía por Covid-19. Fractura reciente del cuerpo esternal, levemente desplazada. Ateromatosis cálcica aortocoronaria y de vasos supraaórticos.